HALLAZGOS: Árbol tráqueo-bronquial principal permeable. Grandes vasos mediastínicos de trayecto y calibre normales. Los nódulos pulmonares sólidos descritos en examen anterior se mantienen de igual número y tamaño, ubicados en el segmento basal posterior del lóbulo inferior derecho de 5 y 3 mm (imagen 202 y 208). Otro pequeño nódulo de 2 mm en el segmento basal posterior del lóbulo inferior izquierdo (imagen 232). No se observa derrame pleural ni pericárdico. No se identifica adenopatías mediastínicas. Corazón de tamaño normal. No se observa lesiones óseas torácicas destructivas. Reservorio en hemitórax derecho con catéter con extremo distal en vena cava superior.
IMPRESIÓN DIAGNÓSTICA: Pequeños nódulos pulmonares bilaterales estables en tamaño y número.